Tomografía computada de tórax

Hallazgos:
Examen limitado por artefacto de movimiento. En estas condiciones: Aorta torácica de calibre y trayecto conservados en todos sus segmentos. No se observan signos de hematoma intramural, flaps de disección ni úlceras penetrantes. Algunas placas de ateroma calcificadas a nivel del arco aórtico. La aorta ascendente mide 28 mm y el tronco de la arteria pulmonar 22 mm. Corazón de tamaño normal. Pericardio fino. Linfonodos mediastínicos de tamaño normal. Superficies pleurales sin alteraciones. Árbol traqueo-bronquial principal permeable. Se observan áreas de enfisema pulmonar centrolobulillar a nivel del lóbulo superior derecho. Destaca una opacidad nodular de 15 mm en el segmento posterior del lóbulo superior derecho. En el segmento posterior del lóbulo inferior izquierdo se observa un nódulo sólido de 9 mm que realza en forma significativa en las fases contrastadas. Nódulo ovalado adosado a la superficie pleural entre el lóbulo superior e inferior izquierdo de 8 mm. En los segmentos declives de ambos pulmones se observa áreas de retículo sin signos de panalización. Esqueleto torácico sin lesiones.

Impresión:
Ateromatosis aortica, sin signos de compluicación Nódulo pulmonar izquierdo sólido y opacidad pseudonodular derecha, inespecíficas. Se sugiere controlar. Compromiso intersticial bibasal, que puede corresponder a cambios fibróticos iniciales. Enfisema centrilobilullar apical bilateral. Ateromatosis cálcica aórtica.